TC DE TÓRAX

HALLAZGOS:
Examen técnicamente adecuado, con buena opacificación de la arteria pulmonar y sus ramas. Defecto de llene compatible con trombo a nivel subsegmentario segmento basal anterior del lóbulo inferior izquierdo. Tronco de la arteria pulmonar de 28 mm de diámetro. Cámaras cardiacas de tamaño conservado, con relación VD/VI < 1. Grandes vasos mediastínicos sin alteraciones. No se observan linfonodos mediastínicos aumentados de tamaño. No se observa derrame pleural ni pericárdico. Árbol traqueo-bronquial principal permeable. Pulmones poco insuflados, sin imágenes de condensación ni nódulos mayores a 6 mm. Bandas atelectásicas subsegmentarias en ambas bases pulmonares. Esqueleto torácico con cambios degenerativos multisegmentarios.

IMPRESIÓN DIAGNÓSTICA:
Tromboembolismo pulmonar subsegmentario anterior para el lóbulo inferior izquierdo, sin evidencias de hipertensión pulmonar ni sobrecarga ventricular.